Informe de TC de tórax

Hallazgos:
Examen limitado parcialmente por artefacto de movimiento e hipoinsuflación pulmonar. Árbol traqueo-bronquial principal permeable. No se observa imágenes de condensación. Los pequeños nódulos subpleurales de hasta 4 mm en los segmentos ápico posterior del LSI (imagen 83), lateral del lóbulo medio (imagen 160)) y segmento posterior del lóbulo superior derecho (imagen 122), no han variado de tamaño. No han aparecido nuevos nódulos sospechosos. Superficie pleural y pericardio sin alteraciones. Corazón de tamaño normal. Signos de trombosis antigua de la vena yugular izquierda y vena innominada. Vena cava superior y yugular derecha permeables. Restantes grandes vasos mediastínicos de calibre y trayecto conservados. Ateromatosis calcificada de la aorta, vasos supra aórticos y de arterias coronarias. No se observan linfonodos mediastínicos aumentados de tamaño. Nódulo hipodenso tiroídeo derecho de 4 mm, sin cambios. Esqueleto torácico sin lesiones traumáticas ni infiltrativas evidentes.

Impresión diagnóstica:
Pequeños nódulos subpleurales bilaterales, sin cambios. Ateromatosis aortocoronaria y de vasos supraaórticos. Signos de trombosis antigua de la vena innominada y yugular izquierda.